TOMOGRAFÍA COMPUTADA DE TÓRAX
HALLAZGOS: Se logra adecuada representación de tronco de arteria pulmonar y ramas principales. No se observan defectos de llene sugerentes de trombosis. El tronco de la arteria pulmonar de calibre conservado, mide aproximadamente 25 mm de diámetro. La relación ventrículo derecho - ventrículo izquierdo es menor a 1. Arbol traqueo bronquial principal permeable. Foco de condensación en segmentos posteriores de lóbulo inferior derecho, además se observan algunos múltiples pequeños focos de relleno alveolar a nivel de la porción posterior del lóbulo medio y zonas de atenuacion en vidrio esmerilado centrolobulillares del lóbulo inferior izquierdo que pueden estar en contexto de diseminacion endobronquial. Engrosamiento bronquial mayor al lado derecho No se observan linfonodos mediastínicos aumentados de tamaño. No se observa derrame pleural ni neumotórax. Corazón de tamaño en límite superior. Aorta de trayecto y calibre conservado, permeable.
IMPRESIÓN: Examen negativo para TEP. Compatible con neumonia basal derecha con imagenes sugerentes de diseminacion endobronquial bilaterales.